Informe de TC de tórax
Hallazgos: Masa de bordes espiculados en el segmento basal posterior del LID, de 3.9 x 19 mm, sin cambios. Dos nódulos sólidos en el segmento lateral del lóbulo medio de 3 y 5 mm, sin cambios. Nódulo sólido de 3 mm en segmento superior del LII, sin cambios Nódulo mixto en el segmento basal lateral del LID de mayor tamaño, mide 6 mm. Otro nódulo del segmento basal lateral ha aumentado levemente de tamaño de 4 a 6 mm. Nódulo sólido en segmento basal lateral del LII de mayor tamaño, mide 7 mm. Se observan tres nódulos sólidos no visualizados en examen previo, ubicados en el segmento posterior del LSD de 3 mm, en la región subpleural del segmento apicoposterior del LSI de 3 mm y uno de 5 mm en segmento basal anteromedial del LII, adyacente al diafragma. Arteria pulmonar de calibre levemente aumentado, mide 32 mm. Aorta de calibre normal. Corazón de tamaño normal. Pleura y pericardio sin alteraciones. No se observan linfonodos mediastínicos, hiliares ni parietales aumentados de tamaño. Lesiones óseas blásticas sin cambios significativos.
Impresión diagnóstica: Masa pulmonar derecha sin variaciones significativas. Leve aumento de tamaño de los nódulos pulmonares previamente descritos y aparición de otros nódulos en ambos campos pulmonares. Leve aumento del calibre de la arteria pulmonar. Lesiones óseas sin cambios.